TC de tórax

Descripción de hallazgos:
Vía aérea principal permeable con tubo traqueal a 44 mm de la carina, bien posicionado. Leve engrosamiento bronquial bilateral. Secreciones parcialmente oclusivas en el lóbulo inferior izquierdo. Enfisema paraseptal leve y centroacinar moderado. Escasos focos de condensación en el segmento superior del lóbulo inferior derecho, asociadas a impactaciones mucosas.. Atelectasia parcial de los lóbulos inferiores, predominantemente de los segmentos basales posteriores y laterales. Moderado derrame pleural bilateral no loculado, mayor a derecha. Corazón de tamaño normal. No se observa derrame pericárdico. Calcificación valvular aórtica. Aorta y vasos supraaórticos permeables y de calibre normal. Ateromatosis aórtica, con placas ulceradas en el arco y en la porción torácica descendente y de vasos supraaórticos. Tronco de la arteria pulmonar de 23 mm. No se observan linfonodos mayores de 10 mm. No se identifican lesiones óseas de aspecto agresivo. Fracturas costales bilaterales recientes en su aspecto anterior, levemente desplazadas. Tiroides levemente aumentada de tamaño. Catéter yugular derecho con extremo distal insinuado en aurícula ipsilateral. Catéter Swan-Ganz ingresando vía yugular izquierda y con extremo distal en arteria pulmonar derecha proximal. Sonda gástrica con extremo distal en el fondo.

Impresión:
Moderado derrame pleural bilateral no loculado. Pequeños focos de condensación del lóbulo inferior derecho, considerar aspiración. Atelectasia parcial de los lóbulos inferiores. Moderado enfisema pulmonar. Ateromatosis de aspecto vulnerable aórtica y de vasos supraaórticos. Fracturas costales bilaterales. Bocio difuso.